Tomografía computada de tórax
Hallazgos: Árbol traqueo-bronquial principal permeable. Fenómenos de impactación mucosa en vía aérea distal. Bronquiectasias cilíndricas en el lóbulo medio. Opacidades centrolobulillares mal definidas bilaterales en lóbulo superior derecho, língula y segmento superior del LID, algunas distribuidas en “árbol en brote” en el lóbulo medio. No se observa focos de condensación. Superficie pleural y pericardio sin alteraciones. Silueta cardíaca de tamaño normal. Grandes vasos mediastínicos de calibre y trayecto conservado. Ateromas calcificados del arco aórtico y coronaria izquierda. Engrosamiento parietal asimétrico del esófago cervical que se extiende a la región cervical izquierda, con tejido sólido de límites mal definidos, donde envuelve a los vasos, desplaza hacia anterior la tráquea y el lóbulo tiroideo izquierdo, sin un claro plano adiposo con estas estructuras y que mide aproximadamente 42 x 21 mm en sus mayores dimensiones en el plano axial. Linfonodos retrotraqueal derecho y cervicales inferiores izquierdos de hasta 10 mm. Esqueleto óseo sin lesiones destructivas evidentes.
Impresión diagnóstica: Engrosamiento parietal del esófago cervical de aspecto neoplásico asociado a masa cervical izquierda, con posible invasión vascular, traqueal y tiroidea y adenopatías regionales y mediastínicas. Se sugiere complementar con estudio contrastado. Bronquiectasias del lóbulo medio y signos inflamatorios bronquiales bilaterales, mayores en lóbulo medio. Ateromatosis aortocoronaria.